TC de tórax

Hallazgos:
Árbol tráqueo-bronquial principal permeable. Pulmones bien insuflados, sin imágenes de condensación ni nódulos. Banda atelectásica basal izquierda No se observa derrame pleural. Grandes vasos mediastínicos de trayecto normal. Aumento de calibre del tronco de la arteria pulmonar, mide 32 mm. Adenopatías en el mediastino posterior adyacente a la aorta descendente Corazón de tamaño normal. Adenopatías cervicales inferiores izquierdas y supraclaviculares confluentes, que se extienden al mediastino superior paratraqueal.

Impresión:
Adenopatías en el mediastino posterior, cervicales inferiores y supraclaviculares. Aumento de calibre del tronco de la arteria pulmonar.